Hallazgos: Árbol traqueo-bronquial principal permeable. Enfisema centrolobulillar y paraseptal mayor en los lóbulos superiores. Bronquiectasia en el segmento superior del LID. Pequeños nódulos menores de 4 mm en ambos pulmones. No se observan derrame pleural. Grandes vasos mediastínicos sin alteraciones. La arteria pulmonar mide 22 mm, la aorta ascendente 30 mm y la descendente 23 mm. Calcificaciones parietales aórticas y en arterias subclavia izquierda y coronarias. Linfonodos mediastínicos de tamaño normal. Corazón de tamaño normal. Pericardio sin alteraciones. Lesión lítica y esclerótica en el manubrio esternal. Nódulo tiroideo derecho de 7 mm. Quistes foraminales paravertebrales sin significado patológico. Cambios quirúrgicos mamarios izquierdos.
Impresión: Pequeños nódulos pulmonares de naturaleza indeterminada. Lesión ósea esternal sospechosa de un implante secundario. Enfisema pulmonar. Bronquiectasia en el LID. Ateromatosis aortica y coronaria. Nódulo tiroideo derecho.